TC de tórax

Hallazgos:
Árbol traqueo bronquial principal permeable. No se observa focos de condensación. Material de sutura y cambios de aspecto post quirúrgico en el lóbulo superior izquierdo. Nódulo sólido del segmento basal posterior del lóbulo inferior izquierdo, ha aumentado de tamaño, medía previamente 3 mm, actualmente mide 5 mm (imagen 101). Otro pequeño nódulo de 3 mm en el mismo segmento (imagen 105), sin cambios. Nódulo sólido de 6 mm en el segmento superior del lóbulo inferior derecho (imagen 60), que correspondía a un pequeño nódulo de 3 mm. Hay algunas finas bandas parenquimatosas basales a izquierda, sin cambios. Corazón de tamaño normal. No se observa engrosamiento ni derrame pericárdico. No se observa derrame pleural. Grandes vasos mediastínicos de trayecto y calibre normales. Arteria bronquial derecha prominente hasta 3 mm. No se observa linfonodos mediastíinicos ni hiliares aumentados de tamaño. Esqueleto torácico sin lesiones destructivas.

Impresión:
Nódulos pulmonares bilaterales de aspecto secundario. Cambios post quirúrgicos en el lóbulo superior izquierdo.